INFORME DE TC DE TÓRAX

HALLAZGOS:
Tráquea y grandes bronquios permeables, de calibre normal. Parénquima pulmonar bien insuflado, sin imágenes de consolidación ni nódulos. Superficies pleurales, pericardio sin alteraciones. Corazón y grandes vasos mediastínicos de calibre y trayecto normal, no hay adenopatías mediastínicas. No se demostró lesiones óseas sospechosas.

IMPRESIÓN:
Sin evidencia de diseminación torácica.